Tomografía computada de tórax

Descripción de hallazgos:
Tráquea y bronquios permeables, de calibre conservado, con algunas calcificaciones parietales. Parénquima pulmonar sin focos de condensación. El nódulo de 5mm en la cisura menor, con el aspecto de un linfonodo, no presenta cambios desde examen del 2012. Se observan algunos nódulos pulmonares menores de 3mm, también sin variaciones. Opacidades lineales en el segmento basal anterior derecho de aspecto residual. Placa pleural calcificada en hemitórax izquierdo, sin cambios significativos. No se observa derrame pleural. Pericardio sin alteraciones. Grandes vasos del mediastino de trayecto y calibre normal. Tenue ateromatosis calcificada en arco de la aorta y origen las arterias subclavia izquierda y carótida común derecha. Corazón de tamaño normal. No se observan linfonodos mediastínicos aumentados de tamaño. Pequeños nódulos tiroideos bilaterales. Esqueleto torácico sin lesiones de aspecto agresivo.

Impresión diagnóstica:
Control sin cambios significativos respecto a examen previo. Leve ateromatosis de aorta y vasos supraaórticos.